Tomografía computada de tórax

Hallazgos:
Vía aérea principal permeable. Leve engrosamiento difuso de paredes bronquiales. No se observa focos de condensación. Han aparecido tenues opacidades en vidrio esmerilado en el lóbulo superior derecho y segmento basal posterior del lóbulo inferior derecho. El nódulo sólido de 7 mm en el segmento basal lateral del lóbulo inferior izquierdo se mantiene sin cambios (imagen 185). Pequeño nódulo calcificado en el lóbulo superior derecho (imagen 103), benigno. No se observa derrame pleural. Grandes vasos mediastínicos de calibre conservado. Corazón de tamaño normal. No se observa derrame pericárdico. Calcificaciones coronarias. Adenopatía paracardíaca derecha de menor tamaño, actualmente mide 5 mm (previo de 9 mm). Adenopatía retrocrural izquierda de 11 mm. Reservorio de quimioterapia subcutáneo pectoral derecho, con extremo distal de catéter en vena cava superior. Esqueleto torácico sin lesiones infiltrativas.

Impresión:
Tenues opacidades en vidrio esmerilado en el lóbulo superior e inferior derechos, que impresionan estar en contexto inflamatorio. Nódulo pulmonar en el lóbulo inferior izquierdo, estable. Adenopatía paracardíaca derecha de menor tamaño respecto a estudio previo. Pequeña adenopatía retrocrural izquierda.